Informe de TC de tórax
Descripción de hallazgos: Árbol traqueo bronquial principal permeable. Grandes vasos mediastínicos de trayecto y calibre normal. No se observan linfonodos hiliares o mediastínicos aumentados de tamaño. Corazón de tamaño normal. Moderado derrame pleural izquierdo, asociado a condensación atelectásica del lóbulo inferior, sin cambios con respecto a examen previo. No se observan nódulos pulmonares ni otras alteraciones del parenquima pulmonar.
Impresión: Moderado derrame pleural izquierdo asociado a atelectasia del lóbulo inferior sin cambios significativos con respecto a examen previo.